TC DE TÓRAX
DESCRIPCIÓN DE HALLAZGOS: Árbol traqueo-bronquial principal permeable. No observo imágenes de condensación ni nódulos mayores de 5 mm. Atelectasias de los segmentos medial del lóbulo medio y basales posteriores de lóbulos inferiores. Leve derrame pleural bilateral, mayor derecha. Leve derrame pericárdico. Corazón aumentado de tamaño en forma global, con mayor prominencia del VD y las aurículas Grandes vasos mediastínicos de trayecto normal. Algunas placas de ateroma calcificadas en el arco aórtico. El tronco de la arteria pulmonar mide 33mm de diámetro. No se observa linfonodos mediastínicos aumentados de tamaño. Esqueleto torácico sin lesiones traumáticas recientes ni infiltrativas evidentes. Secuelas de fracturas de arcos costales anteriores derechos. Marcado y difuso edema del tejido subcutáneo tóraco-abdominal. Ascitis.
IMPRESIÓN DIAGNÓSTICA: Derrame pleural bilateral leve, mayor a derecha. Atelectasias basales bilaterales. Cardiomegalia global y aumento de calibre del tronco de la arteria pulmonar. Derrame pericárdico leve. Ascitis.